TOMOGRAFÍA COMPUTADA DE TÓRAX

HALLAZGOS:
Árbol traqueobronquial principal permeable. Secreciones mucosa en la tráquea proximal. Extenso compromiso parenquimatoso por pequeñas lesiones quísticas de pared levemente engrosada, de distribución peribronquial y predominio en los ápices pulmonares donde presentan mayor tamaño. Hacia las bases se observa opacidades en vidrio esmerilado mal definidas y nódulos que impresionan de predominio centrolobulillar en vidrio esmerilado. Superficies pleurales y mediastino sin alteraciones. Corazón de tamaño normal. Principales vasos mediastínicos de trayecto y calibre normales. No se observan adenopatías mediastínicas. No identifico lesiones óseas traumáticas o destructivas en el esqueleto visualizado.

IMPRESIÓN:
Extenso compromiso parenquimatoso por lesiones quísticas peribronquiales, pequeños nódulos centrolobulillares y opacidades en vidrio esmerilado bibasales que impresionan de origen inflamatorio infeccioso. Considerar germen oportunista.